TC de tórax

Hallazgos:
Adecuado contraste de la arteria pulmonar y ramas principales, acentuado artefacto de movimiento respiratorio. No se observa defectos de llene sugerentes de trombos. El tronco de la arteria pulmonar mide 28 mm. Corazón globalmente aumentado de tamaño con una relación ventrículo derecho-ventrículo izquierdo menor a 1. Catéter venoso yugular izquierdo con extremo insinuado en vena cava superior y catéter venoso yugular derecho con extremo en aurícula derecha. Válvula protésica aórtica. Aorta permeable y de calibre conservado, con algunas placas de ateroma parietales. Moderado derrame pericárdico. No se observa linfonodos mediastínicos mayores de 10 mm. Pulmones hipoinsuflados, con extensos focos de condensación que comprometen gran parte de ambos campos pulmonares. Extenso derrame pleural derecho y moderado a izquierda. Signos de esternotomía con suturas metálicas continuas. Sonda enteral con extremo infradiafragmático.

Impresión diagnóstica:
Examen sin evidencias de tromboembolismo pulmonar actual. Extensos focos de condensación pulmonares bilaterales, sugerente de neumonia multilobar. Severo derrame pleural bilateral moderado. Cardiomegalia.